Tomografía computada de tórax
Descripción de hallazgos: Árbol tráqueo-bronquial principal permeable. Grandes vasos mediastínicos de trayecto y calibre normal. La arteria pulmonar mide 22 mm de diámetro. La aorta ascendente mide 30 mm y la descendente 22 mm de diámetro. Pulmones bien insuflados, sin imágenes de condensación. Nódulo en vidrio esmerilado de 4 mm en el lóbulo superior izquierdo. Quiste subpleural de 5 mm de diámetro en aspecto anterior del lóbulo superior izquierdo. No se observa derrame pleural. No se observa linfonodos mediastínicos aumentados de tamaño. Corazón de tamaño normal. Pericardio sin alteraciones. Espondilosis torácica.
Impresión diagnóstica: Nódulo en vidrio esmerilado en lóbulo superior izquierdo. Espondilosis torácica.